Tomografía computada de tórax

Hallazgos:
Contraste adecuado de la arteria pulmonar y sus ramas, no se observaron trombos. Tronco de la arteria pulmonar de calibre normal. Corazón de tamaño normal, no se observa derrame pericárdico. Aorta permeable y de calibre normal, con placas de ateroma calcificadas parietales. No se observa derrame pleural ni adenopatías. Sonda enteral avanzada a estómago. Vía aérea principal permeable. Tubo traqueal con extremo distal a 38 mm de la carina. Extenso de vidrio esmerilado pulmonar bilateral difuso que compromete más aproximadamente 70% del parénquima pulmonar. Focos de condensación - atelectasia en el aspecto anterior de língula, lóbulo medio y lóbulos superiores. Catéter central periférico derecho con extremo distal insinuado en vena cava superior. Sin lesiones óseas de aspecto agresivo. Nódulo en sólido renal derecho, bilobulado, exofítico, con realce periférico, de aproximadamente 36 mm. Imágenes hipodensas cistoídeas en la pelvis renal izquierda, que pueden corresponder a quistes parapiélicos o a hidronefrosis.

Impresión:
Sin evidencia tromboembolismo pulmonar. Neumonía multifocal, concordante con antecedente clínico. Ateromatosis aórtica. Nódulo sólido renal derecho, de aspecto neoplásico.